INFORME DE TC DE TÓRAX

DESCRIPCIÓN DE HALLAZGOS:
Árbol traqueo bronquial permeable, con pequeño traqueocele derecho. Alteración severa de la arquitectura pulmonar caracterizado por opacidad reticular intralobulillar, de predominio subpleural y apicobasal, con bronquiectasias y bronquielectasias por tracción. Focos pequeño periféricos de relleno alveolar hacia el lóbulo superior izquierdo que sugieran un componente de neumonía organizada. No se demostró panalización. No se observa derrame pleural. Corazón de tamaño aumentado. No se observa derrame pericárdico. Grandes vasos mediastínicos de trayecto normal, con aumento de calibre del troco de la arteria pulmonar, que mide 30 mm. Calcificaciones en aorta descendente. Aumento de tamaño de linfonodos mediastínicos sub aórtico paratraqueal y subcarinal de hasta 10 mm no confluentes. Espondilosis dorsal leve. No se observan lesiones infiltrativas óseas.

IMPRESIÓN:
Fibrosis pulmonar con patrón de posible UIP, componente de neumonía organizada en lóbulo superior izquierdo. Ateromatosis leve de aorta.